Descripción de hallazgos: Examen técnicamente adecuado, con buena opacificación de la arteria pulmonar y sus ramas. Defecto de llene central con dilatación a nivel de la arteria segmentaria basal posterior del lóbulo inferior derecho, compatible con trombo, asociado a focos de relleno alveolar y vidrio esmerilado en los segmentos basales de dicho lóbulo, mayores en el basal posterior. Pequeños defectos de llene subsegmentarios lingulares compatible con trombos. Tronco de la arteria pulmonar de 25 mm de diámetro. Cámaras cardíacas de tamaño conservado, con relación VD/VI < 1. Aorta de calibre normal. Árbol traqueo-bronquial principal permeable. Foco de condensación y atelectasia basal izquierdo. Atelectasias subsegmentarias en lóbulo medio y língula. Leve derrame pleural derecho y laminar a izquierda. No se observan linfonodos mediastínicos aumentados de tamaño. Superficies pleurales y pericardio sin alteraciones. Esqueleto torácico sin lesiones traumáticas ni infiltrativas evidentes. Calcificación en el seno renal derecho que puede corresponder a cálculo.
Impresión diagnóstica: Tromboembolismo pulmonar agudo segmentario derecho y subsegmentario lingular, sin sobrecarga del VD, asociado a signos de infarto - hemorragia pulmonar del lóbulo inferior derecho. Foco de condensación y atelectasias basal izquierdo. Leve derrame pleural derecho y laminar izquierdo.